Tomografía computada de tórax
Hallazgos: Árbol traqueobronquial principal permeable con escasa secreciones a nivel de la tráquea. Retículo periférico con gradiente ápico basal asociado a bronquiectasias por tracción de predominio en lóbulos inferiores y, en menor grado, en língula y lóbulo medio. No se observa panalización. Trazas de enfisema centrolobulillar. No se observan nódulos mayores de 3 mm. No se observa derrame pleural. Corazón de tamaño normal. Ateromatosis cálcica de las arterias coronarias. Grandes vasos mediastínicos de calibre y trayecto normal. Placas ateroma cálcicas en el arco aórtico y aorta descendente. Linfonodos hiliares o mediastínicos levemente aumentados de tamaño. Espondilosis dorsal.
Impresión: Enfermedad pulmonar difusa con elementos de fibrosis, con patrón concordante con probable UIP. Mínimo enfisema centrolobulillar. Ateromatosis aortocoronaria.